Tomografía computada de tórax

Descripción de hallazgos:
Árbol traqueo-bronquial principal permeable. Pulmones adecuadamente insuflados, sin imágenes de condensación ni nódulos superiores de 6 mm. Atelectasias subsegmentarias en ambas bases pulmonares. No se observa derrame pleural ni pericárdico. Corazón de tamaño normal. Grandes vasos mediastínicos de trayecto y calibre normales. Ateromatosis aortocoronaria y en los segmentos proximales de el tronco braquiocefálico, subclavia derecha y la arteria carótida común izquierda. Adenopatía subcarinal de 12 x 16 mm, de aspecto inespecífico. Columna torácica con cambios degenerativos y el condrosis multisegmentaria. Cuerpos vertebrales de T7, T11 y T12 se observan de aspecto cuneiforme, compatibles con fracturas por insuficiencia de aspecto antiguo. Resto del esqueleto torácico sin lesiones óseas traumáticas ni destructivas.

Impresión:
Cuerpos vertebrales de T7, T11-T12 acuñados, sugerentes de fracturas antiguas. Ateromatosis aortocoronaria, de tronco braquiocefálico, subclavia derecha y de carótida común izquierda. Adenopatía subcarinal de aspecto inespecífico.